Informe de TC de tórax

Hallazgos:
Arbol tráqueo-bronquial principal permeable, con algunas secreciones a nivel de la tráquea proximal. No se observan imágenes de condensación. Nódulo calcificado de 5 mm en el segmento superior del lóbulo inferior izquierdo de aspecto benigno. Atelectasias subsegmentarias basales izquierdas. Superficie pleural y pericardio sin alteraciones. Corazón de tamaño normal. Ateromas calcificados de arterias coronarias. Grandes vasos mediastínicos de calibre y trayecto conservado. El tronco de la arteria pulmonar mide 24 mm. Placas ateromatosas aórticas de aspecto complejo y ateromatosis de vasos supraaórticos calcificadas. No se observan linfonodos aumentados de tamaño en el mediastino. Linfonodo calcificado subcarinal de 6 mm de aspecto benigno. Esqueleto torácico sin lesiones traumáticas ni destructivas evidentes.

Impresión:
Ateromatosis aórtica, de vasos supraaórticos y de arterias coronarias.